Tomografía computada de tórax
Descripción de hallazgos: Árbol traqueo bronquial principal permeable. Pulmones sin imágenes de condensación. No se observan nódulos pulmonares sospechosos. Enfisema pulmonar centrolobulillar y paraseptal, de predominio en lóbulos superiores. Opacidades pulmonares reticulares finas de predominio basal y periférico, asociadas a bronquioloectasias y bronquiectasias por tracción. No se observa panalización. Corazón de tamaño normal. Grandes vasos mediastínicos de trayecto y calibre normales. Placas de ateroma calcificadas parietales aórticas, en troncos supraaórticos y coronarias. No se observan linfonodos mediastínicos aumentados de tamaño.
Impresión diagnóstica: Enfisema asociado a fibrosis pulmonar. Ateromatosis aórtica y de arterias coronarias.